INFORME DE TC DE TÓRAX

DESCRIPCIÓN DE HALLAZGOS:
Vía aérea central permeable. No se observa imágenes de condensación. Atelectasia parcial de ambos lóbulos inferiores. Derrame pleural leve bilateral, con un componente intracisural a izquierda. Mínimo neumotórax bilateral, mayor a derecha. Pericardio sin alteraciones. Corazón de tamaño normal. Calcificación del anillo mitral. Tronco de la arteria pulmonar de 21 mm de diámetro. Placas ateromatosas calcificadas en el arco aórtico, aorta descendente, vasos supraaórticos y en arterias coronarias. No se observa linfonodos mediastínicos aumentados de tamaño. Ascenso de asa de colon hacia la cavidad torácica, por anterior al corazón y los vasos mediastínicos, con una anastomosis esofago-colónica a altura de C7, concordante con el antecedente quirúrgico. Colección líquida con pequeñas burbuja de gas retroesternal y lateral izquierda a la anastomosis, de aproximadamente 23 x 21 x 65 mm, con leve realce parietal, sin alteración de la atenuación del tejido adiposo circundante. Trayecto de esofagostomía cervical inferior izquierdo, con leve cantidad de líquido y gas, así como en relación al trayecto del esófago torácico resecado. Pequeña adenopatía de 6 mm en cadena mamaria interna derecha. No se observa adenopatías mediastínicas por criterio de tamaño. Esqueleto torácico sin lesiones destructivas evidentes. Reservorio de quimioterapia en la región pectoral y vía venosa central derechas, ambos con extremo distal insinuado en la aurícula derecha. Sonda enteral ingresando por el esófago superior, con extremo distal en abdomen. Clips metálicos en región pectoral izquierda.

IMPRESIÓN:
Cambios postquirúrgicos de esofagogastrectomía, con ascenso colónico retroesternal. Pequeña colección líquida retroesternal izquierda, según lo descrito. Derrame pleural bilateral leve, asociado a atelectasia parcial de lóbulos inferiores. Mínimo neumotórax bilateral. Ateromatosis aortocoronaria y de vasos supraaórticos.